TC de tórax

Hallazgos:
Árbol traqueo-bronquial principal permeable. Pulmones adecuadamente insuflados, sin imágenes de condensación ni nódulos. Superficies pleurales y pericardio sin alteraciones. Corazón de tamaño normal. Grandes vasos mediastínicos de trayecto y calibre normales. No se observan linfonodos mediastínicos aumentados de tamaño. Reservorio de quimioterapia subcutáneo, sobre el músculo pectoral mayor izquierdo con extremo distal del catéter en vena cava superior. Esqueleto torácico sin lesiones.

Impresión diagnóstica:
Examen sin signos de diseminación en el tórax.